Tomografía computada de tórax
Antecedentes clínicos: Trasplante hepático por cirrosis y NASH. Screening de recidiva de HCC.
Descripción de hallazgos: El árbol traqueo- bronquial principal permeable. Pulmones sin imágenes de condensación ni nódulos pulmonares sospechosos. Superficies pleurales y pericardio sin alteraciones. Cuerpo metálico de 6 mm adyacente al diafragma derecho. Corazón de tamaño normal. Grandes vasos mediastínicos permeables, de calibre y trayecto normales. Tronco de la arteria pulmonar con un diámetro de 27 mm. No se observan linfonodos mediastínicos aumentado de tamaño. No se observan lesiones óseas traumáticas ni destructivas en el esqueleto torácico. Espondilosis dorsal. Glándula tiroides aumentada de tamaño, con nódulos hipodensos bilaterales.
Impresión diagnóstica: Bocio nodular.